Informe de TC de tórax
Hallazgos: Vía aérea principal permeable. Arquitectura pulmonar conservada. No se observa imágenes de condensación ni nódulos sospechosos. Superficie pleural y pericardio sin alteraciones. Grandes vasos mediastínicos de trayecto y calibre normal. Disminución de calibre de vena yugular interna izquierda. Corazón de tamaño normal. Pequeñas calcificaciones coronarias y en el plano valvular aórtico. No se observa linfonodos mediastínicos aumentados de tamaño ni derrame pleural. Esqueleto torácico sin lesiones destructivas. Vesícula biliar con contenido denso. Granulomas calcificados en hígado y bazo. Hernia hiatal con contenido adiposo.
Impresión diagnóstica: Pequeñas calcificaciones coronarias. Hernia hiatal. Hallazgos sugerentes de microlitiasis vesicular.